Tomografía computada de tórax

Hallazgos:
Tráquea y bronquios principales permeables. Pulmones sin imágenes de condensación ni nódulos sospechosos. Tampoco hay signos de enfermedad pulmonar intersticial. Mínimo enfisema pulmonar centrolobulillar. No hay derrame pleural ni pericardico. Corazón de tamaño normal. Ateromatosis coronaria. Grandes vasos mediastínicos de trayecto y calibre normales. Ateromatosis aortica y de vasos supra-aórticos. No se observan linfonodos mediastínicos aumentados de tamaño. Esqueleto torácico sin lesiones de aspecto agresivo. Lesiones hipodensas de aspecto quístico hepáticas y renal derecha.

Impresión:
Ateromatosis aortocoronaria y de vasos supra-aórticos.